HALLAZGOS: Tráquea y bronquios principales permeables. Ha disminuido la definición de la imagen en vidrio esmerilado del LII, la cual ya no se aprecia categóricamente. Pulmones adecuadamente insuflados, sin imágenes de condensación ni nódulos sospechosos. Superficies pleurales y pericardio sin alteraciones. Corazón de tamaño normal. El VI es prominente. Grandes vasos mediastínicos de trayecto y calibre conservado. No se aprecian linfonodos mediastínicos aumentado de tamaño. Esqueleto torácico sin lesiones traumáticas ni destructivas.
IMPRESIÓN DIAGNÓSTICA: Examen sin hallazgos sugerentes diseminación en el tórax.